INFORME DE TC DE TÓRAX
HALLAZGOS: Adecuado contraste de arteria pulmonar y ramas principales. No se observa defectos de llene sugerentes de trombos. El tronco de la arteria pulmonar mide aproximadamente 20 mm. Corazón de tamaño conservado, con una relación VD - VI menor a 1. Aorta torácica de calibre conservado, con placas de ateroma parcialmente calcificadas parietales y en troncos supraaórticos, especialmente en arteria subclavia izquierda. Linfonodos mediastínicos de tamaño normal, algunos calcificados. Vía aérea principal permeable. Leve ascenso del hemidiafragma izquierdo. Pequeña área de relleno alveolar periférica en la língula. Fenómenos atelectásicos en lóbulo medio, língula y lóbulos inferiores. No se observa derrame pleural. Pequeña hernia diafragmática posterior derecha con contenido adiposo y pequeña hernia hiatal por deslizamiento Nódulo calcificado tiroideo izquierdo de 6 mm.
IMPRESIÓN DIAGNÓSTICA: Examen sin evidencias de tromboembolismo pulmonar. Ateromatosis cálcica aórtica y de troncos supraaórticos. Pequeña área de relleno alveolar lingular.